Descripción de hallazgos:
Árbol traqueo - bronquial principal permeable. Grandes vasos mediastínicos de calibre y trayecto conservado, con algunas pequeñas placas cálcicas parietales en arco aórtico. Pulmones regularmente insuflados, sin evidencias de condensación. Se identifica nódulo lingular de 3 mm en el LSI y tres nódulos en el segmento superior del lóbulo inferior derecho de 5, 3, y 3,5 mm. Respectivamente Gruesa banda parenquimatosa pulmonar derecha y banda atelectásica izquierda. Adenopatía axilar derecha y en ventana aorto pulmonar de hasta 11 mm. Leve derrame pleural izquierdo y laminar derecho. Corazón de tamaño normal.

Impresión diagnóstica:
Nódulos pulmonares bilaterales, de naturaleza indeterminada. Adenopatía axilar derecha y mediastínica. Leve derrame pleural izquierdo y laminar derecho.